TOMOGRAFÍA COMPUTADA DE TÓRAX
DESCRIPCIÓN DE HALLAZGOS: Arteria pulmonar y sus ramas lobares y segmentarias permeables, de calibre y trayecto conservados, sin imágenes intraluminales sugerentes de trombos. Aorta de trayecto y calibre normales. Placa ateromatosa calcificada en el arco aortico Cavidades cardíacas de tamaño normal No observo linfonodos mediastinicos aumentados de tamaño. Tráquea y bronquios principales permeables. Parénquima pulmonar de adecuada transparencia Leve dilatacion bronquial del segmento medial del lóbulo medio y del segmento superior del lóbulo inferior derecho, compatibles con bronquiectasias, asociado a atelectasia laminar paracisural. No se observan condensaciones. Lesion nodular solida en el tercio superior del riñon derecho, de 23mm.
IMPRESIÓN DIAGNÓSTICA: Exámen sin signos actuales de TEP. Nodulo renal derecho. Se sugiere estudio dirigido.